Informe de TC de tórax

Hallazgos:
Tráquea y bronquios permeables, de calibre normal. En el parénquima pulmonar persisten los signos de enfermedad pulmonar intersticial de similares características observado en estudio previo del año 2011. No se observa focos de condensación ni nódulos superficies pleurales normales. Grandes vasos de configuración y calibre conservado. Calcificaciones parietales aórticas y de arterias coronarias. Corazón de tamaño normal. Linfonodos mediastínicos sin alteraciones. No se observa lesiones óseas. Incidentalmente se visualizan 2 formaciones nodulares en el lóbulo derecho de 10 mm de diámetro aproximadamente.

Impresión diagnóstica:
Signos de enfermedad intersticial sin cambios significativos al comparar con estudio previo. Ateroesclerosis aórtica y de arterias coronarias. Nódulo tiroideos derechos.